Informe de TC de tórax
Descripción de hallazgos: Árbol tráqueo-bronquial principal permeable. Condensación con broncograma aéreo de los segmentos apical y posterior del lóbulo superior derecho. Densidades en vidrio esmerilado peribroncovasculares de predominio periférico en el lóbulo inferior derecho. Atelectasias subsegmentarias bibasales y en lóbulo medio. Derrame pleural bilateral, de leve cuantía a derecha y laminar a izquierda. Opacidad medistínica en el espacio prevascular sugerente de remanente tímico. Linfondos mediastínicos prominentes, los paratraqueales inferiores y subcarinales miden hasta 7 mm en su eje menor. Linonodo hiliar derecho aumentado de tamaño, mide 11 mm en su eje menor. Corazón de tamaño normal. Grandes vasos mediastínicos de trayecto y calibre normales.
Impresión: Condensación del lóbulo superior derecho. Densidades en vidrio esmerilado del lóbulo inferior derecho, de origen posiblemente inflamatorio. Derrame pleural bilateral de leve cuantía, mayor a derecha. Linonodo hiliar derecho aumentado de tamaño.